DESCRIPCIÓN DE HALLAZGOS: Árbol traqueo bronquial principal permeable. Pulmones sin focos de condensación. No se observa nódulos pulmonares de aspecto sospechoso. No se observa derrame pleural. Superficies pleurales y pericardio sin alteraciones. Corazón de tamaño normal. Grandes vasos mediastínicos son de trayecto y calibre normal. Linfonodos mediastínicos son de tamaño normal. No se observa lesiones óseas infiltrativas en esqueleto torácico.
IMPRESIÓN DIAGNÓSTICA: Examen sin signos de diseminación torácica.